TC de tórax

Hallazgos:
Árbol tráqueo-bronquial principal permeable. Grandes vasos mediastínicos de trayecto y calibre normal. Foco de condensación basal del lobulo inferior derecho, con área hipodensa en el segmento basal anterior y nódulo hipodenso en el segmento basal posterior. En el segmento medial del lobulo medio se observa finas bandas parenquimatosas perifericas, algunas de las cuales se incurvan en la superficie pleural y coalescen en un pequeño foco denso periférico, asociado a una zona de engrosamiento pleural, sugerente de atelectasia redonda. Derrame pleural derecho extenso, con imagen de discreto aumento de grosor irregular en la pared posterior. Micronódulos subpleurales a derecha. Pequeño engrosamiento pleural focal en el tercio medio del hemitórax izquierdo. Linfonodos hiliares derechos y linfonodos subcarinales aumentados de tamaño. Corazón de tamaño normal.

Impresión:
El conjunto de hallazgos (derrame, engrosamiento irregular y adenopatías) sugiere enfermedad pleural neoplásica (primaria o secundaria). La imagen de atelectasia redonda y engrosamiento pleural puede indicar exposición a asbesto. Las imágenes hipodensas en relación al foco de condensación del lóbulo inferior derecho son inespecíficas y pueden traducir enfermedad infecciosa o neoplásica.